Hallazgos: Tráquea y bronquios principales permeables. No se observa focos de condensación pulmonar. Nódulo de 5 mm (imagen 222) en el segmento basal lateral del lóbulo inferior derecho, parcialmente calcificado en la periferia, sin cambios. Nódulo calcificado de 2 mm (imagen 119) en segmento superior de la língula, parcialmente calcificado, sin cambios. No se identifica nuevas imágenes nodulares. Pleura y pericardio sin alteraciones. Corazón de tamaño normal. Grandes vasos mediastínicos de calibre y trayecto normales. Sin linfonodos mediastínicos ni hiliares mayores a 10 mm. Escaso tejido tímico en mediastino anterior. No se observa lesiones óseas destructivas.
Impresión: Nódulos pulmonares bilaterales sin cambios significativos.